HALLAZGOS: Tráquea y bronquios principales permeables. Extensa condensación cavitada en el lóbulo superior derecho, asociada a otras imágenes cavitadas más pequeñas en ambos lóbulos superiores, asociadas a nódulos centrolobulillares con morfología “en árbol en brote” también de predominio superior y en el lóbulo medio. Pericardio sin alteraciones. Corazón de tamaño normal. Grandes vasos mediastínicos de trayecto y calibre normales. Adenopatías subcarinales y paratraqueales de hasta 21 mm. Esqueleto torácico sin lesiones.
IMPRESIÓN: Extensa condensación cavitada en el LSD, asociada a opacidades centrolobulilares en árbol en brote bilaterales. Considerar infección por TBC e infección por germen oportunista. Adenopatías mediastínicas de hasta 21 mm, posiblemente reactivas.